Informe de TC de tórax

Hallazgos:
Arteria pulmonar adecuadamente contrastada, de calibre normal. No se observan defectos de llene sugerentes de tromboembolismo pulmonar. Aorta de calibre conservado, permeable. Corazón de tamaño normal, con relación VD/VI menor de 1. Electrodos de marcapaso en aurícula y ventrículo derecho. No se observan adenopatías mediastínicas. No se observan focos de condensación, masas pulmonares ni derrame pleural. Tenues imágenes hipoventilatorias bibasales. Lesión nodular de 15 mm con densidad de partes blandas, en relación a agujero de conjunción derecho de D8-D9, que determina remodelación ósea y que podría corresponder a schwanoma. De estimarse clínicamente necesario se podría caracterizar dirigidamente con RM de columna dorsal.

Impresión:
Examen negativo para tromboembolismo pulmonar.